Hallazgos:
El pequeño nódulo de 3 mm. ubicado en el lóbulo medio no presenta cambios de morfología ni tamaño. No han aparecido otros nódulos. No se observan focos de condensación. Superficies pleurales normales. Grandes vasos de configuración y calibre conservado. Calcificaciones parietales aórticas. Corazón de tamaño normal. Linfonodos hiliares y mediastínicos de tamaño conservado.

Impresión diagnóstica:
Pequeño nódulo pulmonar derecho sin cambios al comparar con estudio previo.